Descripción de hallazgos:
Árbol tráqueo bronquial permeable. Algunas atelectasias basales subsegmentarias. No se observan focos de condensación. Atelectasias subsegmentarias también en el lóbulo medio y lóbulo superior izquierdo. Los nódulos pulmonares sólidos persisten de similar tamaño, el mayor en el segmento ápico posterior superior izquierdo, mide 5 mm (Imagen 13). Nódulos calcificados bilaterales, tampoco presentan cambios significativos. El nódulo subsólido para cisural del segmento posterior del lóbulo superior derecho, persiste sin cambios, mide 8,5 mm. Corazón de tamaño normal. Grandes vasos mediastínicos de trayecto y calibre conservado. Ateromatosis aorto coronaria y de los troncos supra aórticos. Calcificaciones en el plano de la válvula mitral. No se observa derrame pericárdico. No se observa engrosamiento ni derrame pleural. No se observa linfonodos mediastínicos ni hiliares aumentados de tamaño. Ganglios calcificados en el hilio izquierdo. Hernia hiatal por deslizamiento sin cambios. Espondilosis dorsal multisegmentaria. No se observan lesiones óseas traumáticas ni destructivas de aspecto agresivo.

Impresión diagnóstica:
Control de nódulos pulmonares de naturaleza indeterminada, sin cambios significativos. Ateromatosis aortocoronaria. Calcificación del anillo mitral.